TC de tórax
Hallazgos: Vía aérea principal permeable. Engrosamiento bronquial difuso y leve dilatación de la vía aérea central. No se observan imágenes de condensación. Nódulos sólidos pulmonares en el segmento anterior de lóbulo superior derecho de 4 mm (imagen 182), en el segmento basal anteromedial del lóbulo inferior izquierdo de 4 mm (imagen 226) y de 3 mm en el segmento apicoposterior de lóbulo superior izquierdo (imagen 90). Moderado enfisema centrolobulillar y paraseptal. Bulas apicales en el lóbulo superior derecho, la de mayor tamaño mide 26 mm. Corazón de tamaño normal. No se observa derrame pleural. Pericardio sin alteraciones. No se observa adenopatías mediastínicas. Esqueleto torácico sin lesiones de aspecto agresivo. Leve disminución de altura anterior de vértebras dorsales medias e inferiores.
Impresión: Nódulos pulmonares bilaterales, de naturaleza indeterminada. Moderado enfisema pulmonar.